Informe de TC de tórax
Descripción de hallazgos: Tráquea y bronquios principales permeables. Pulmones adecuadamente insuflados, sin imágenes de condensación. No se identifican nódulos pulmonares sospechosos. Como variante anatómica se identifica un lóbulo de la vena ácigos. Superficies pleurales sin alteraciones. Grandes vasos mediastínicos de calibre y trayecto conservado. Corazón de tamaño normal. No se observa derrame pericárdico. No se identifican linfonodos mediastínicos aumentados de tamaño. Esqueleto óseo torácico sin lesiones destructivas. Reservorio de quimioterapia en la pared torácica superior izquierda, cuyo catéter presenta su extremo distal en la vena innominada.
Impresión: Estudio sin evidencias de diseminación intratorácica secundaria.